TC de tórax

Antecedentes clínicos:
Disnea en estudio.

Hallazgos:
Tráquea y bronquios permeables. Leve engrosamiento de paredes bronquiales. Impactación mucosa en la vía aérea bilateral. Numerosas opacidades nodulares centrolobulillares y otras agrupadas que corresponden a impactación mucosa o inflamación de la vía aérea distal. Pequeñas imágenes de relleno alveolar en la base derecha y periférica en língula y lóbulo medio. Nódulo de 5 mm en el lóbulo inferior derecho, de contorno bien definido y homogéneo (imagen 129) Banda atelectásica en el lóbulo superior derecho. Superficies pleurales normales. Aorta torácica y arteria pulmonar de calibre conservado. Placas de calcio en la pared aórtica y arterias coronarias. Corazón de tamaño normal. Linfonodos mediastínicos de tamaño normal. Hernia hiatal por deslizamiento con gran parte del estómago en el tórax. Estructura ósea sin lesiones destructivas o infiltrativas.

Impresión:
Impactación mucosa de la vía aérea, signos inflamatorios bronquiales y de la vía aérea distal bilateral. Hernia hiatal.